Hallazgos:
Tráquea y bronquios principales permeables. Compromiso pulmonar difuso caracterizado por áreas de relleno alveolar asociadas a bronquiolectasias por tracción, de distribución preferente periférica y basal, sin evidencias de panalización. Nódulos pulmonares calcificados compatibles con granulomas a nivel del lóbulo medio. No observo enfisema. Aorta torácica con abundantes calcificaciones también presente en arterias coronarias. Adenopatías paratraqueales inferiores y subcarinales, algunas calcificadas. Corazón aumentado de tamaño. Cerclaje de alambre esternal. No observo derrame pleural ni pericárdico.

Impresión:
Compromiso pulmonar difuso, el patrón impresiona compatible con neumonía organizada, con elementos de fibrosis. Cardiopatía coronaria operada. Adenopatías mediastínicas.